Tomografía computada de tórax
Hallazgos: VIA AEREA: sin alteraciones. PULMON : predomina un patrón reticular intralobulillar de distribución periférica, en algunas zonas con bronquiectasias por tracción y distorsión de la arquitectura lobulillar, lo que sugiere fibrosis. No se observa panal. No se observa atenuación en vidrio esmerilado. No hay predominio de las alteraciones en el eje cráneo caudal. MEDIASTINO: linfonodos menores de 10 mm de diámetro en el eje menor. Arteria pulmonar de calibre en el limite normal superior. Placas ateromatosas calcificadas en las paredes aorticas. Cámaras cardiacas de tamaño normal. Calcificaciones intraventriculares izquierdas en zona de proyección de los músculos papilares. Calcificaciones en arterias coronarias. ABDOMEN: nodulo calcificado de 7 mm en el espesor del lóbulo hepático derecho. Bazo aumentado de tamaño.